TC de tórax

Hallazgos:
Se obtuvo buena representación del tronco y las ramas de la arteria pulmonar. No se observan defectos de llenado sugerentes de trombos. El calibre del tronco de la arteria pulmonar alcanza 2,5 cm. (normal hasta 2,8 cm). Aumento de tamaño de camaras cardiacas derechas. La relación entre el diámetro del ventrículo derecho y el ventrículo izquierdo es mayor a 1. Se observa imágenes de enfisema centrolobulillar y paraseptal en ambos pulmones con distribución predominante en los lóbulos superiores. Atelectasias subsegmentarias bibasales No se observa derrame pericárdico ni derrame pleural. El calibre de las arterias bronquiales se encuentra dentro de lo normal.

Impresión:
Examen negativo para TEP. Enfisema pulmonar,